TC de tórax
Descripción de hallazgos: Vía aérea central permeable. Leve engrosamiento bronquial. Atelectasias en banda bibasales. No se observan focos de condensación ni nódulos sospechosos. Trazas de enfisema pulmonar centroacinar y leve paraseptal. Superficies pleurales sin alteraciones. Dilatación de ventrículo y aurícula derechos. No se observa derrame pericárdico. Calcificaciones coronarias. Grandes vasos mediastínicos de trayecto calibre normales. Placas de ateroma en troncos supraaórticos, arco aórtico y aorta descendente. Menor calibre de la vena yugular interna derecha, pudiera reflejar secuelas de trombosis. Hernia hiatal y leve dilatación del esófago torácico en su tercio medio, ambas con contenido líquido. No se observa adenopatías mediastínicas, linfonodos axilares derechos levemente aumentados de tamaño hasta 11 mm. Tampoco hay evidencia de lesiones óseas agresivas. Cambios degenerativos multisegmentarios de la columna dorsolumbar. Lesiones hipodensas pequeñas en el esqueleto torácico, inespecíficas.
Impresión: Dilatación de cámaras cardiacas derechas. Ateromatosis aortocoronaria y de troncos supraaórticos. Mínimo enfisema pulmonar. Hernia hiatal no complicada. Pequeñas adenopatías axilares derechas. Lesiones hipodensas óseas, inespecíficas.